Tomografía computada de tórax

Descripción de hallazgos:
Artefacto de movimiento en ambas bases pulmonares. Vía aérea principal permeable. No identifico focos de de condensación. Nódulo sólido subpleural de 3 mm en segmento apicoposterior del lóbulo superior izquierdo (imagen 132), indeterminado. No se identifica derrame pleural ni neumotórax. Corazón de tamaño normal, sin derrame pericárdico significativo. Grandes vasos mediastínicos de trayecto y calibre normales. Ateromatosis aórtica, y de vasos supraaórticos. No se observan adenopatías mediastínicas. Esqueleto torácico sin lesiones de aspecto agresivo. Esternotomía en línea media ni cambios postquirúrgicos en región hiliar izquierda. Imagen de aspecto quístico hepática que debe 22 mm en segmento VI.

Impresión:
Examen sin signos de neumonía. Pequeño nódulo sólido subpleural en lóbulo superior izquierdo, indeterminado. Ateromatosis aórtica y vasos supraaórticos.